Hallazgos: Árbol traqueo-bronquial principal permeable. Secreciones mucosas en el interior de la tráquea y engrosamiento de paredes bronquiales. Lesiones cicatriciales asociado a bronquiolectasias por tracción y enfisema paraseptal en ambos lóbulos superiores sin cambios. Pulmones sin imágenes de condensación. Pequeños nódulos pulmonares bilaterales sin cambios respecto a examen previo. No han aparecido nuevos nódulos. Superficies pleurales y pericardio sin alteraciones. Corazón de tamaño normal. Grandes vasos mediastínicos de trayecto y calibre normales. No se observan linfonodos mediastínicos mayores a 10 mm. Esqueleto torácico sin lesiones traumáticas ni infiltrativas evidentes.
Impresión: Nódulos pulmonares sin cambios respecto a estudio previo. Leve enfisema paraseptal.